Tomografía computada de tórax

Hallazgos:
Árbol traqueo bronquial principal permeable. Pulmones adecuadamente insuflados, sin imágenes de condensación ni nódulos. Superficies pleurales lisas, sin derrame pleural. Grandes vasos mediastínicos de calibre conservado, sin alteraciones. Linfonodos mediastínicos de tamaño normal. Corazón de tamaño conservado. Pericardio sin alteraciones.

Impresión:
Examen sin hallazgos de significado patológico.